Informe de TC de tórax

Hallazgos:
Árbol traqueo bronquial principal permeable. Pequeña imagen nodular endobronquial que se extiende hacia el bronquio fuente derecho, que se mantiene estable respecto a estudio previo. Parénquima pulmonar con patrón reticular y leve vidrio esmerilado, asociado a bronquiectasias por tracción, de predominio periférico y en gradiente apico-basal. Areas de panalización en lóbulos inferiores. Todos estos hallazgos de mayor cuantía que en examen previo de octubre No se observan focos de condensación ni nódulos sospechosos Superficies pleurales sin alteraciones. Tronco de arteria pulmonar mide 31 mm. Demás vasos mediastínicos de calibre normal. Calcificaciones parietales aorticas. Corazón de tamaño normal. Pericardio sin alteraciones. Linfonodos mediastínicos menores a 10 mm. Esqueleto torácico sin alteraciones. Vía biliar prominente que se afina hacia distal. Hernia hiatal por deslizamiento

Impresión:
Enfermedad pulmonar difusa, con patrón UIP , de mayor cuantía que en estudio previo. Leve aumento de calibre del tronco de arteria pulmonar estable. Ateromatosis cálcica aórtica